TOMOGRAFÍA COMPUTADA DE TÓRAX

DESCRIPCIÓN DE HALLAZGOS:
Vía aérea principal permeable. Tubo traqueal a 18 mm de la carina. Divertículo traqueal posterolateral derecho. Focos de vidrio esmerilado parcheados peribroncovasculares en los lóbulos superiores. Atelectasia casi completa del lóbulo inferior derecho y atelectasia en banda del lóbulo inferior izquierdo. Leve derrame pleural derecho. Menor calibre de la vena yugular interna izquierda, posiblemente secuela de trombosis. Catéter central derecho con extremo insinuado en vena cava superior. Grandes vasos mediastínicos permeables y calibre conservado. Várices periesofágicas. Corazón de tamaño normal, no se observa derrame pericárdico. Sonda enteral avanzada a abdomen. No se observaron adenopatías. Nódulo sólido por detrás del lóbulo tiroideo derecho, que no ha variado. Acuñamiento del cuerpo vertebral T12.

IMPRESIÓN DIAGNÓSTICA:
Atelectasia del lóbulo inferior derecho. Leve derrame pleural derecho. Focos de vidrio esmerilado en los lóbulos superiores, que puede ser de origen inflamatorio. Resto del examen sin cambios significativos.